Informe de TC de tórax

Hallazgos:
Examen técnicamente adecuado, con buena opacificación de la arteria pulmonar y sus ramas. No se observan defectos de llene en el árbol arterial pulmonar compatibles con trombos. Tronco de la arteria pulmonar de calibre normal ( 25 mm de diámetro). Cámaras cardiacas de tamaño conservado, con relación VD/VI < 1. Aorta de trayecto y calibre normal. No se observan linfonodos mediastínicos aumentados de tamaño. Superficies pleurales y pericardio sin alteraciones. Árbol traqueo-bronquial principal permeable. Pulmones adecuadamente insuflados, sin imágenes de condensación. No se observan nódulos pulmonares sospechosos mayores de 5 mm de diámetro. Pequeño foco de enostosis en el arco anterior de la séptima costilla derecha. Aumento de tamaño tiroideo.

Impresión:
Examen sin evidencias de tromboembolia pulmonar. Bocio tiroideo.